TC de tórax

Descripción de hallazgos:
Árbol traqueo bronquial principal permeable. No se observa imágenes de condensación. Nódulos y opacidades nodulares bilaterales, la mayor subpleural de 6 mm en el lóbulo medio. Bandas atelectásicas bibasales. Leve derrame pleural izquierdo y laminar derecho. Grandes vasos mediastínicos de calibre y trayecto conservados. Pericardio un sin alteraciones. Corazón de tamaño normal. Linfadenopatías cervicales inferiores izquierdas de hasta 15 mm y paracardíacas izquierdas de 5 mm. Esqueleto torácico sin lesiones de aspecto agresivo.

Impresión:
Nódulos pulmonares bilaterales, de aspecto inespecífico. Derrame pleural bilateral leve. Adenopatías cervicales inferiores izquierdas y paracardíacas.